TOMOGRAFÍA COMPUTADA DE TÓRAX
HALLAZGOS: Árbol traqueo-bronquial principal permeable. Pulmones adecuadamente insuflados, sin imágenes de condensación ni nódulos sospechosos. Pequeños nódulos subpleurales derechos de 4 mm (Imagen 94), 5 mm (Imagen 139), e izquierdo de 4 mm (Imagen 198); los dos primeros presentes en estudio previo, sin cambios. Tenues imágenes reticulares periféricas basales izquierdas. Atelectasia subsegmentaria basal izquierda. Superficies pleurales y pericardio sin alteraciones. Corazón de tamaño normal. Grandes vasos mediastínicos de trayecto y calibre normales. No se observan linfonodos mediastínicos aumentados de tamaño. Esclerosis en el cuerpo esternal lateralizado a izquierda, con pérdida del trabeculado habitual y mínima expansión ósea. Impresiona estar presente en el examen anterior, sin cambios significativos. Cambios degenerativos multisegmentarios. Imágenes radiolúcidas compatibles con hemangiomas en cuerpos vertebrales dorsolumbares, sin cambios. Reservorio de quimioterapia en pared torácica anterior derecha, con extremo distal del catéter en vena cava superior. en la región axilar izquierda aumentado de tamaño, de milímetros en el eje menor que no era evidente en el estudio previo. Engrosamiento del plano cutáneo y cambios quirúrgicos en la mama izquierda.
IMPRESIÓN: Leve esclerosis del cuerpo esternal inespecífica, sin cambios significativos. No podemos descartar una lesión ósea secundaria. Linfonodo axilar izquierdo levemente aumentada tamaño y que no estaba presente en estudio anterior. Nódulos subpleurales bilaterales, sin variaciones.